DESCRIPCIÓN DE HALLAZGOS: Árbol traqueo-bronquial principal permeable. Pulmones sin imágenes de condensación. Nódulos de 3 mm del segmento lateral lóbulo medio (imagen 140) y de la língula (imagen 149), sin cambios según lo descrito en examen previo. No han aparecido nódulos sospechosos. Superficies pleurales y pericardio sin alteraciones. Corazón de tamaño normal. Grandes vasos mediastínicos de trayecto y calibre conservados. Ateromatosis calcificada aórtica, de vasos supraaórticos y coronarios. No se observa linfonodos mediastínicos aumentados de tamaño. Esqueleto torácico sin lesiones traumáticas ni infiltrativas.
IMPRESIÓN: Control de nódulos pulmonares bilaterales, aparentemente sin cambios.